TC DE TÓRAX

DESCRIPCIÓN DE HALLAZGOS:
Árbol traqueo bronquial principal permeable. Nódulo pulmonar de 5 mm en el lóbulo medio, subpleural (imagen 186). Tenues opacidades en vidrio esmerilado peribroncovasculares en los segmentos basales del lóbulo inferior derecho. Superficies pleurales y pericardio sin alteraciones. Corazón de tamaño normal. Grandes vasos mediastínicos de trayecto y calibre normales. No se observa linfonodos mediastínicos aumentados de tamaño. Esqueleto torácico sin lesiones traumáticas ni destructivas.

IMPRESIÓN DIAGNÓSTICA:
Nódulo pulmonar derecho de naturaleza indeterminada. Tenue vidrio esmerilado basal derecho, inespecífico, pudiera ser origen inflamatorio.